TC de tórax

Descripción de hallazgos:
Vía aérea principal permeable. No se observa focos de condensación. Algunas bandas parenquimatosas posiblemente atelectásicas bilaterales. No se identifica neumotórax ni derrame pleural, tampoco nódulos pulmonares de carácter sospechoso. Tenue vidrio esmerilado parcheado pulmonar bilateral. Grandes vasos mediastínicos permeables. El tronco arteria pulmonar mide 31 mm. Corazón de tamaño normal. Leve a moderado derrame pericárdico. Calcificaciones parietales aórticas. Hernia hiatal por deslizamiento, con fondo gástrico ascendido al tórax. Linfonodos paratraqueales inferiores derechos de hasta 11 mm. No se observa lesiones óseas de carácter agresivo.

Impresión:
Tenue vidrio esmerilado parcheado bilateral, inespecífico. Dilatación de la arteria pulmonar. Pequeñas adenopatías paratraqueales inferiores derechas. Leve a moderado derrame pericárdico. Hernia hiatal. Ateromatosis aórtica.